TC de tórax
Descripción de hallazgos: Árbol tráqueo-bronquial principal permeable. Grandes vasos mediastínicos de trayecto y calibre normales. No se observan imágenes de condensación ni nódulos. Moderado derrame pleural bilateral asociado a atelectasia pasiva de lóbulos inferiores. No se observa linfonodos mediastínicos aumentados de tamaño. Corazón de tamaño normal.
Impresión: Moderado derrame pleural bilateral asociado a atelectasia pasiva de lóbulos inferiores.